Antecedentes: Cáncer de colon. Control.
Hallazgos: Tráquea y bronquios permeables. Tráqueocele derecho. No se observan focos de condensación ni nódulos sospechosos. Patrón de atenuación en mosaico que se acentúa en espiración, lo que sugiere atrapamiento aéreo. No se observa derrame pleural. Grandes vasos mediastino de trayecto y calibre conservado. Placas de ateroma en la pared aórtica. Corazón de tamaño normal. No se observan linfonodos hiliares o mediastínicos aumentados de tamaño. No se observan lesiones óseas.
Impresión diagnóstica: Examen sin hallazgos sugerentes de diseminación secundaria en el tórax. Hallazgos sospechosos de atrapamiento aéreo. Aterosclerosis aórtica.